Informe de TC de tórax
Hallazgos: Tráquea y bronquios principales permeables. Estructuras vasculares mediastínicas de trayecto y calibre normales. No se observa linfonodos mediastínicos aumentados de tamaño. Remanente de tejido tímico en mediastino anterior Corazón de tamaño normal. Pericardio fino. No se observa derrame pleural.
Impresión: Sin evidencia de diseminación intratorácica de su enfermedad de base.